Descripción de hallazgos: Vía aérea principal permeable. No se observa focos de condensación. Superficies pleurales lisas. No se observa derrame pleural. Corazón de tamaño normal. Calcificaciones de la válvula aórtica. Calcificaciones coronarias. Grandes vasos del mediastino de calibre normal. Ateromatosis cálcica aórtica y de troncos supraaórticos. No se observa adenopatías mediastínicas. Várices periesofágicas inferiores. No se observa lesión ósea traumática ni destructiva del esqueleto torácico. Signos de daño hepático crónico. Esplenomegalia.
Impresión: Estudio sin evidencia de diseminación torácica. Ateromatosis aortocoronaria y de troncos supraaórticos. Signos de daño hepático crónico y evidencias de hipertensión portal, con esplenomegalia y várices periesofágicas.